Informe de TC de tórax

Hallazgos:
Tráquea y bronquios fuentes permeables, de paredes engrosadas. Falta de representación de los bronquios del lóbulo medio, el que presenta atelectasia crónica casi completa, con algunas zonas de parénquima del segmento lateral hipodenso oligohémico, que presenta algunas estructuras tubulares hipodensas. Pequeño espolón bronquial hacia posterior del bronquio intermedio, con aspecto del bronquio cardíaco. Banda pleuroparenquimatosa en lóbulo superior derecho, de aspecto residual. No observo focos de condensación ni nódulos pulmonares de aspecto sospechoso. Nódulo poligonales subpleurales en lóbulo inferior izquierdo (imagen 168, 165) con características de linfonodo intrapulmonar. Superficies pleurales y pericardio sin alteraciones. Corazón de tamaño normal. Grandes vasos mediastínicos de trayecto y calibre normal. No observo linfonodos mediastínicos mayores de 10 mm. Esqueleto torácico sin lesiones traumáticas ni destructivas. Clips quirúrgicos de colecistectomía. Aumento de densidad del tejido adiposo adyacente a la arteria mesentérica superior, no caracterizable en este estudio.

Impresión:
Atelectasia crónica del lóbulo medio, con signos de anomalía bronquial congénita ¿atresia bronquial?. Cambios de aspecto inflamatorio perivasculares en el tronco celíaco, que se sugiere estudiar dirigidamente.